Informe de TC de tórax

Hallazgos:
Vía aérea principal permeable. No se observa focos de condensación ni nódulos pulmonares sospechosos. No se observa derrame pleural. Superficie pleural lisa. Grandes vasos mediastínicos permeables y de calibre normal. Corazón de tamaño normal, sin derrame pericárdico. No se observa adenopatías mediastínicas ni hiliares. Tiroides con un nódulo heterogéneo en el lóbulo izquierdo de 15 mm. Esqueleto torácico sin lesiones traumáticas ni infiltrativas.

Impresión diagnóstica:
Nódulo tiroideo izquierdo.